HALLAZGOS:
Estudio subóptimo con falta de opacificación distal de las arterias pulmonares. Defecto de llene en la bifurcación de las ramas para el segmento anterior y apicoposterior del lóbulo superior izquierdo, que determina leve aumento de calibre del vaso y se extiende a través de estos, compatible con trombo agudo. Existe la dilatación del tronco arteria pulmonar, actualmente de 24 mm. Cámaras cardiacas de tamaño conservado, con relación VD/VI >1. No se observa derrame pericárdico. Restantes grandes vasos mediastínicos sin alteraciones. Adenopatía paratraqueal superior derecha y subcarinal, de hasta 14 mm. Árbol traqueo-bronquial principal permeable. Aumento de tamaño de los focos de condensación - atelectasia de ambos lóbulos inferiores. En lóbulos superiores y medio se observa aparición de nuevos focos de condensación peribroncovasculares, y disminución de tamaño y densidad de los focos antiguos. Han aparecido leve derrame pleural derecho, con densidad líquida. Esqueleto torácico sin lesiones. Espondilosis vertebral. Se ha instalado catéter venoso central subclavio izquierdo con extremo distal en vena braquiocefálica ipsilateral. Catéter venoso central derecho sin cambios. Tubo traqueal a 20 mm de la carina. Sonda enteral con extremo distal infradiafragmático.

IMPRESIÓN:
Tromboembolismo pulmonar en la bifurcación de las ramas para segmento anterior y apicoposterior de lóbulo superior izquierdo con signos sobrecarga derecha e hipertensión pulmonar. Aumento de las condensaciones - atelectasias de los lóbulos inferiores, con aparición de nuevos focos en lóbulos superiores y disminución de tamaño y densidad de los focos antiguos. Hallazgos descritos son sugerentes de organización. Leve derrame pleural derecho. Resto del estudio sin cambios significativos.